Tomografía computada de tórax

Hallazgos:
Adecuado contraste de la arteria pulmonar y sus ramas. Dilatación y defecto de llene hipodenso en la rama para el segmento anterior del lóbulo superior derecho compatible con trombo. Otro defecto similar en rama para el segmento basal medial del lóbulo inferior derecho. Tronco arterial pulmonar de calibre normal. Cámaras cardíacas de tamaño conservado. No se observa derrame pericárdico. Aorta torácica de calibre normal. No se observa derrame pleural. No se identifica adenopatías mediastínicas. Vía aérea principal permeable. No se observa focos de condensación ni nódulos pulmonares de carácter sospechoso. No se observa lesiones óseas destructivas.

Impresión:
Tromboembolismo pulmonar segmentario derecho, sin signos de sobrecarga ventricular derecha.